Informe de TC de tórax
Hallazgos: En el territorio vascular pulmonar no se observan defectos de llene que sugieran tromboembolismo. El tronco de la arteria pulmonar es de calibre normal y la relación VD/VI es menor de 1. En la aorta descendente se observa una disección con un flap en la íntima desde el hiato aórtico hacia distal a la emergencia de las arterias renales. El máximo diámetro aórtico es de 5,7 cm. En la región superior de esta disección se observa un engrosamiento de la pared aórtica que puede corresponder a un hematoma organizado. Corazón de tamaño normal. En el parénquima pulmonar no se observan focos de condensación. Bandas atelectásicas basales bilaterales. No observo nódulos pulmonares.
Impresión: Examen negativo para tromboembolismo pulmonar. Disección aórtica tipo B, con un diámetro máximo de la aorta de 5,7 cm.